TC de tórax
Descripción de hallazgos: Vía aérea principal permeable. No se observa imágenes de condensación. Tenues opacidades reticulares en la periferia del lóbulo medio y lóbulo inferior derecho. No se observa derrame pleural. Grandes vasos mediastínicos de calibre conservado, con algunas placas de ateroma parietales calcificadas en la aorta. Corazón levemente aumentado de tamaño. Linfonodos mediastínicos de tamaño normal. Nódulos en el istmo tiroídeo, con realce periférico tras la administración de medio de contraste, uno de ellos de 25 mm, con extensión al mediastino anterosuperior. Pequeña hernia diafragmática posterior derecha con contenido adiposo.
Impresión: Bocio nodular endotorácico. Ateromatosis cálcica aórtica y de arterias coronarias. Opacidades reticulares periféricas pulmonares derechas, inespecíficas.